Informe de TC de tórax
Hallazgos: Árbol tráqueo-bronquial principal permeable. Grandes vasos mediastínicos de trayecto y calibre normal. Calcificaciones parietales aorticas. Persiste la escasas imágenes de enfisema pulmonar. Nódulo 4 mm en el segmento anterior de ambos lóbulos superiores, de mayor tamaño que en examen previo. Nódulo calcificado de 8mm en segmento superior del lóbulo inferior izquierdo, en relación a la cisura mayor, sin cambios. Nódulo calcificado de 3 cm (en plano oblicuo cráneo caudal) ubicado entre segmentos basal lateral y anterior del lóbulo inferior izquierdo, de bordes irregulares, de similares características respecto a tomografía previa. En el estudio contrastado presenta un realce de 14 UH con respecto al basal. No se observa derrame pleural. No se observa linfonodos mediastínicos aumentados de tamaño. Corazón de tamaño normal.
Impresión diagnóstica: Nódulos pulmonares sin cambios.